TC de tórax
Hallazgos: Aorta ascendente levemente dilatada, mide 38 mm de diámetro. Arco aórtico y aorta descendente de trayecto y calibre habitual. No se identifican imágenes sugerentes de hematomas intramurales, flap de disección o úlceras en todo su trayecto. Vasos supraaórticos permeables, sin alteraciones. El tronco de la arteria pulmonar mide 27 mm. Corazón de tamaño normal. No se observa derrame pericárdico. No se observan linfonodos mediastínicos ni hiliares aumentados de tamaño. Árbol traqueobronquial principal permeable. No se observan focos de condensación ni nódulos pulmonares sospechosos. No se observa derrame pleural. Estructura ósea sin lesiones de aspecto agresivo. Acentuada cifosis dorsal. Anquilosis ósea de los cuerpos vertebrales T11-T12 y L1. En las porciones visibles del abdomen se identifica múltiples lesiones hipodensas hepáticas de aspecto quísticas y múltiples quistes renales bilaterales. Ateromatosis calcificada aórtica a nivel infrarrenal.
Impresión: Estudio de aorta torácica sin evidencia de patología aguda. Leve dilatación de la aorta ascendente. Anquilosis ósea entre T11-T12 y L1. Enfermedad poliquística hepatorrenal. Ateromatosis cálcica de la aorta abdominal.